TOMOGRAFÍA COMPUTADA DE TÓRAX
HALLAZGOS: Adecuado contraste de la arteria pulmonar y sus ramas. No se observa defectos de llene sugerentes de trombos. Tronco arterial pulmonar de calibre normal. Corazón de tamaño normal. No se observa derrame pericárdico. Calcificaciones en arterias coronarias. Aorta torácica de calibre normal, con algunas placas de ateroma parcialmente calcificadas parietales. Troncos supraaórticos elongados. Vena yugular interna derecha pequeña. Presencia de circulación colateral venosa en la pared torácica anterior derecha superior. No se observa adenopatías. Pequeña hernia hiatal por deslizamiento. Atelectasia segmentaria basal lateral en el lóbulo inferior izquierdo y atelectasias subsegmentarias bibasales. No se observa derrame pleural. Vía aérea principal permeable, con secreciones en el lumen de la tráquea. Engrosamiento bronquial difuso leve. No se observa focos de condensación ni nódulos pulmonares de aspecto sospechoso. Esqueleto torácico sin lesiones infiltrativas. Pequeño nódulo cortical renal derecho de 12 mm, inespecífico.
IMPRESIÓN: Sin evidencia de tromboembolismo pulmonar. Atelectasias bibasales. Ateromatosis aortocoronaria. Signos de trombosis venosa crónica yugular interna derecha. Pequeña hernia hiatal.